HALLAZGOS: Examen técnicamente adecuado, con buena opacificación de la arteria pulmonar y sus ramas. No se observan defectos de llene en el árbol arterial pulmonar compatibles con trombos. Tronco de la arteria pulmonar de 32 mm de diámetro. Aumento de tamaño de las cavidades cardíacas izquierdas, con relación VD/VI < 1. Resto de los grandes vasos mediastínicos sin alteraciones. Ateromatosis aortocoronaria. Adenopatías paratraqueales derechas de 12 mm. Leve derrame pleural bilateral, mayor derecho. Pericardio fino. Árbol traqueo-bronquial principal permeable. Lesión polipoidea de la de 9 mm en el lumen de la tráquea inmediatamente por sobre la carina, que impresiona corresponder a secreción. Engrosamiento de las paredes bronquiales bilateral. Focos de vidrio esmerilado de predominio axial y porción declive de lóbulos inferiores, asociado a engrosamiento septal liso. No se observan imágenes de condensación ni nódulos sospechosos en éstas condiciones. Esqueleto torácico sin lesiones destructivas. Incidentalmente se observan colecistolitiasis y engrosamiento de las glándulas suprarrenales bilaterales. Pequeña hernia hiatal.
IMPRESIÓN: Examen sin evidencias de tromboembolismo pulmonar. Signos de congestión pulmonar. Leve derrame pleural bilateral, mayor a derecha. Aumento de tamaño de las cavidades cardíacas izquierdas. Aumento del calibre del tronco arteria pulmonar, que estar en contexto de hipertensión pulmonar. Ateromatosis aortocoronaria. Colecistolitiasis. Signos de hiperplasia suprarrenal bilateral.